INFORME DE TC DE TÓRAX

HALLAZGOS:
Árbol traqueo-bronquial principal permeable. Densidades nodulares centrolobulillares en vidrio esmerilado bilaterales, mal definidas, algunas con disposición en árbol en brote, de distribución parchada, más confluente en el lóbulo superior derecho. Dos opacidades focales lineales, asociadas a bronquiolectasias adyacentes, ubicadas en el segmento apical del lóbulo superior y basal medial del lóbulo inferior derecho, de aspecto residual. Mínimo enfisema centroacinar en los lóbulos superiores. Dos pequeños nódulos pulmonares de 3 mm en el segmento basal posterior del lóbulo inferior derecho. No se observa derrame pleural. Corazón de tamaño normal. Pericardio sin alteraciones. Grandes vasos mediastínicos de trayecto y calibre normales. No se observan linfonodos mediastínicos aumentados de tamaño. Algunos Linfonodos hiliares bilaterales de aspecto reactivo. Esqueleto torácico sin lesiones traumáticas ni infiltrativas evidentes. Espondilosis dorsal.

IMPRESIÓN DIAGNÓSTICA:
Los hallazgos descritos son compatibles con bronquiolitis infecciosas bilateral. Mínimo enfisema pulmonar. Pequeños nódulos pulmonares derechos de naturaleza ineterminada.